Informe de TC de tórax
Hallazgos: Examen técnicamente adecuado, con buena opacificación de la arteria pulmonar y sus ramas. No se observan defectos de llene en el árbol arterial pulmonar compatibles con trombos. Tronco de la arteria pulmonar de 25 mm de diámetro. Cámaras cardiacas de tamaño conservado, con relación VD/VI < 1. Ateromatosis cálcica coronaria. Grandes vasos mediastínicos sin alteraciones. Escasa ateromatosis cálcica de la aorta torácica que se acentúa en los segmentos abdominales visibles. Dilatación de la arteria bronquial derecha, mide 3,2 mm, la que impresiona irrigar lóbulo superior derecho. Linfonodos calcificados en el mediastino, sin cambio. No se identifican adenopatías hiliares ni mediastínicas. Superficies pleurales y pericardio sin alteraciones. Árbol traqueo-bronquial principal permeable. Engrosamiento bronquial difuso asociado algunos tapones mucosos distales Pulmones imágenes de condensación. Banda pleuroparenquimatosa con algunas calcificaciones en el lóbulo superior derecho asociado a algunas bronquiectasias por tracción ,de aspecto cicatricial, sin cambios. Discreto patrón en mosaico bilateral con disminución de atenuación de los vasos pulmonares adyacentes a las zonas hipodensas. Ha aparecido un nódulo pulmonar de 10 mm de diámetro con contornos irregulares ubicado en el segmento anterior del lóbulo superior derecho (imagen 81). Nódulo pulmonar en el segmento superior del lóbulo inferior derecho descrito en examen previo sin cambios significativos. Han aparecido numerosos nódulos centrolobulillares de predominio en los lóbulos superiores y con algunas imágenes en árbol en brote sugerentes de bronquiolitis. Escasas atelectasias subsegmentarias bibasales. Esqueleto torácico sin lesiones. Resto sin cambios significativos.
Impresión: Examen sin signos de tromboembolismo pulmonar. Dilatación de la arteria bronquial derecha. Opacidades irregulares pleuro parenquimatosas biapicales, mayores a derecha con algunas calcificaciones del atelectasia parcial del segmento posterior del lóbulo superior derecho, sin cambios. Nódulos centrolobulillares bilaterales de predominio apical con algunas imágenes en árbol en brote, engrosamiento bronquial difuso, discreto patrón en mosaico sugerentes de bronquiolitis. Aparición de un nódulo pulmonar en el segmento anterior del LSD. Controlar. Ateromatosis cálcica aórtica y coronaria.